Tomografía computada de tórax
Hallazgos: Árbol traqueo-bronqueal principal permeable. No se observa imágenes de condensación ni nódulos sospechosos. Superficies pleurales y pericardio sin alteraciones. No se observa derrame pleural, derrame pericárdico ni neumotórax. Corazón de tamaño normal. Grandes vasos mediastínicos de calibre conservado. No se observa adenopatías mediastínicas, hiliares ni axilares. Esqueleto torácico sin lesiones de aspecto agresivo ni rasgos de fractura. Esteatosis hepática. Nódulo de Schmorl en el cuerpo vertebral de T11.
Impresión: TC de tórax sin hallazgos de significado patológico. Esteatosis hepática.